DESCRIPCIÓN DE HALLAZGOS:
Examen limitado por artefacto de movimiento respiratorio. No se observan defectos de llene en el árbol arterial pulmonar compatibles con trombos. Tronco de la arteria pulmonar de 29 mm de diámetro. Ambas cámaras cardiacas aumentadas de tamaño, con relación VD/VI < 1. Grandes vasos mediastínicos sin alteraciones. No se observan linfonodos mediastínicos aumentados de tamaño. Pericardio sin alteraciones. Árbol traqueo-bronquial principal permeable. Pulmones hipoinsuflados. condensación basal izquierda asociada a moderado derrame pleural. Atelectasia de segmento posterior del lóbulo inferior derecho. No se observa neumotórax. Esqueleto torácico sin lesiones traumáticas ni infiltrativas evidentes.

IMPRESIÓN:
Examen sin evidencias de tromboembolismo pulmonar. Condensación basal izquierda y derrame de moderada cuantía ipsilateral. Atelectasia de segmento posterior del lóbulo inferior derecho. Cardiomegalia global.